Informe de TC de tórax

Hallazgos:
Examen limitado por artefacto de movimiento. Se obtuvo buena representación del tronco y las ramas de la arteria pulmonar. No se observan defectos de llenado sugerentes de trombos. Calibre del tronco de la arteria pulmonar alcanza 2,4 cm, dentro de límites normales. La relación entre el diámetro del ventrículo derecho y el ventrículo izquierdo es menor a 1. Corazón de tamaño normal, no se observa derrame pericardico. A nivel del parénquima pulmonar no observo focos de condensación. Finas bandas atelectásicas bi basales. Leve derrame pleural izquierdo. Ateromatosis de aorta a nivel del arco y aorta descendente sin estenosis significativa. Hernia hiatal con contenido adiposo.

Impresión:
Examen negativo para TEP. Ateromatosis aorta torácica. Leve derrame pleural izquierdo.